INFORME DE TC DE TÓRAX

HALLAZGOS:
Árbol traqueobronquial principal permeable. Atelectasias subsegmentarias basales izquierdas. Cambios posactínicos caracterizados por fibrosis y bronquiectasias por tracción en LSI y en segmento superior del LII. Cambios posquirúrgicos de mastectomía izquierda. Parénquima pulmonar sin imágenes de condensación. Nódulo sólido pericisural de 3 mm en el segmento posterior del LSD, sin cambios significativos (imagen 126). No han aparecido otros nódulos pulmonares. Superficies pleurales y pericardio sin alteraciones. Corazón de tamaño normal. Grandes vasos mediastínicos de trayecto y calibre normales. Ateromatosis mixta del arco aórtico y aorta descendente. No se observa linfonodos mediastínicos aumentados de tamaño. Múltiples lesiones en el esqueleto óseo de aspecto secundario conocidas, sin cambios significativos. Fractura por aplastamiento de T3. Cambios degenerativos de la columna vertebral.

IMPRESIÓN:
Control de cáncer de mama sin variaciones significativas al comparar con estudio previo.